TOMOGRAFÍA COMPUTADA DE TÓRAX

HALLAZGOS:
Árbol traqueo-bronquial principal permeable. No se observa imágenes de condensación. Nódulo de 4 mm en segmento anteromedial del LII y otro de 2 mm en segmento anterior del LSD, sin cambios respecto a examen previo. No han aparecido nuevos nódulos. Superficies pleurales y pericardio sin alteraciones. Corazón de tamaño normal. Grandes vasos mediastínicos de trayecto y calibre normales. No se observa linfonodos mediastínicos aumentados de tamaño. No se observa lesiones óseas destructivas. Prótesis humeral izquierda.

IMPRESIÓN DIAGNÓSTICA:
Pequeños nódulos pulmonares bilaterales, estables.